Informe de TC de tórax

Hallazgos:
Vía aérea principal permeable. Atelectasia parcial de los lóbulos inferiores y segmento lingular inferior. Pequeño nódulo pulmonar de 2 mm subpleural derecho (imagen 166). Moderado derrame pleural derecho y leve a izquierda. No se observan alteraciones de las superficies pleurales. Grandes vasos mediastínicos de trayecto y calibre normales. Ateromatosis cálcica aórtica, de vasos supraaórticos y de arterias coronarias. Corazón de tamaño normal. No se observa derrame pericárdico. No se observa linfonodos mediastínicos aumentados de tamaño. En cortes abdominales, no se observa cambios significativos respecto a examen del 10 de Marzo de 2014, evidenciándose signos de carcinomatosis peritoneal y adenopatías gastrohepáticas.

Impresión:
Derrame pleural bilateral mayor a derecha. Atelectasia parcial de lóbulos inferiores y língula. Ateromatosis aortocoronaria y de vasos supra aórticos.